TC de tórax
Hallazgos: Clips quirúrgicos en el hilio del LM. Resto de vía aérea central permeable. Resolución de los focos de condensación en LSI. Mayor insufllación den ambos lóbulos inferiores, observándose las atelectasias parciales de menor magnitud. Mínimo neumotórax derecho residual, con menor cantidad de gas subpulmonar en el lecho quirúrgico. Disminución del derrame pleural derecho, aún de moderada cuantía, con densidad de agua. Ya no es visible el lóculo del tercio superior. Derrame pleural izquierdo leve, no loculado, de menor cuantía. Drenaje tipo pigtail, con extremo distal en el aspecto posterior de la cavidad pleural derecha. Corazón de tamaño normal. No se observa derrame pericárdico. Grandes vasos mediastínicos permeables y de calibre normal. Catéter venoso de inserción periférica izquierdo con extremo distal en la aurícula derecha. No se observan linfonodos mediastínicos aumentados de tamaño. Esqueleto torácico sin lesiones de aspecto agresivo.
Impresión diagnóstica: Control de neumonía multifocal izquierda con resolución parcial de focos de condensación. Derrame pleural bilateral, mayor a derecha, de menor cuantía en este control, sin signos de loculación. Reexpansión parcial de atelectasias de lóbulos inferiores.